Descripción de hallazgos: Se obtiene contraste adecuado de la arteria pulmonar. Tronco de la arteria pulmonar de calibre normal. No se observa defectos de llene sugerentes de trombo. Arterias bronquiales de calibre normal. Cámaras cardiacas de tamaño normal. Relación VD/VI menor a 1. No se observa derrame pericardico. Árbol tráqueo-bronquial principal permeable. Aorta de calibre y trayecto normal. Placas ateromatosas calcificadas. Disminución de tamaño de la opacidad focal periférica del segmento basal lateral del lobulo inferior derecho. No se observa derrame pleural. No se observa linfonodos mediastínicos aumentados de tamaño. Corazón de tamaño normal.
Impresión diagnóstica: Sin evidencias de trombo residual. Opacidad focal del lobulo inferior derecho de menor tamaño, compatible con infarto pulmonar.